Hallazgos: Leve ascenso del hemidiafragma izquierdo. Vía aérea principal permeable. No se observa focos de condensación ni nódulos pulmonares sospechosos. No se identifica derrame pleural. Grandes vasos del mediastino permeables y de calibre normal. Corazón de tamaño normal. No se observa derrame pericárdico. No se identifica adenopatías mediastínicas, hiliares ni axilares. Esqueleto torácico sin lesiones destructivas.
Impresión: Sin hallazgos patológicos.